Tomografía computada de tórax
Hallazgos: Tráquea y bronquios principales permeables. Tubo traqueal bien situado. Los bronquios segmentarios basales del lóbulo inferior izquierdo se observan ocupados posiblemente por secreciones. Cambios quirúrgicos de esofagectomía. Ha disminuido de tamaño las colecciones del mediastino posterior y paravertebrales que se observan en el estudio anterior. Actualmente las colecciones presentan contenido líquido y aéreo que forman un pequeño nivel a derecha y escasas burbujas aéreas en la colección del lado izquierdo. Pequeña colección líquida superior paratraqueal izquierda de 21 mm. Ha disminuido significativamente el derrame pleural izquierdo en correspondencia con la instalación de tubos de drenaje, uno en la región apical y otro en el tercio inferior. En el lado derecho se ha instalado tubo de drenaje en la región apical y otro en el tercio medio, con relación parcial con las colecciones derechas mediales previamente descritas. Persisten las atelectasias pulmonares de los lóbulos inferiores. Corazón de tamaño normal. Grandes vasos mediastínicos de trayecto y calibre normales. Catéter venoso yugular derecho con extremo distal en vena cava superior. Múltiples linfonodos mediastínicos aumentados de tamaño, de aspecto reactivo, el de mayor tamaño paratraqueal derecho bajo mide 10 mm. No se identifican lesiones óseas traumáticas ni de aspecto agresivo. Enfisema de partes blandas de leve. Corchetes quirúrgicos cervicales y en línea media supraumbilical.
Impresión: Cambios quirúrgicos de esofagectomía que se acompañan de significativa disminución de tamaño de las colecciones del mediastino posterior y paravertebrales. Es difícil precisar si las colecciones paravertebrales corresponden a lesiones pleurales o extrapleurales Disminución significativa del derrame pleural tabicado izquierdo.